TOMOGRAFÍA COMPUTADA DE TÓRAX
HALLAZGOS: Examen técnicamente adecuado, con buena opacificación de la arteria pulmonar y sus ramas. No se observan defectos de llene en el árbol arterial pulmonar compatibles con trombos. Tronco de la arteria pulmonar de 32 mm de diámetro. Cámaras cardiacas de tamaño aumentado globalmente, de predominio auricular mayor a derecha, con relación VD/VI < 1. Se identifica defecto de llene hipodenso a nivel de la orejuela izquierda compatible con trombo. Prótesis valvular mitral. Ateromarosis calcificada de aorta y arterias coronarias. Grandes vasos mediastínicos sin alteraciones. No se observan linfonodos mediastínicos aumentados de tamaño. Superficies pleurales y pericardio sin alteraciones. Árbol traqueo-bronquial principal permeable. Se ha retirado tubo traqueal. Secreciones a nivel de la tráquea proximal. Tenue opacidad en vidrio esmerilado hacia el lóbulo superior izquierdo. No se observa imágenes de condensación ni nódulos sospechosos. Atelectasia bibasales. Sonda enteral avanzada hacia el estomago. Esqueleto torácico sin lesiones traumáticas ni infiltrativas evidentes. Alambres continuos de esternotomía.
IMPRESIÓN DIAGNÓSTICA: Examen sin evidencias de tromboembolismo pulmonar. Opacidad en vidrio esmerilado del lóbulo superior izquierdo inespecífico que pudiese ser de origen inflamatorio, o manifestación de leve hemorragia alveolar. Atelectasias bibasales. Cardiomegalia. Trombo en la orejuela izquierda. Dilatación de la arteria pulmonar.